Hallazgos:
Examen técnicamente adecuado, con buena opacificación de la arteria pulmonar y sus ramas. No se observan defectos de llene en el árbol arterial pulmonar compatibles con trombos. Tronco de la arteria pulmonar de 28 mm de diámetro. Cámaras cardiacas de tamaño conservado, con relación VD/VI < 1. Aumento de volumen de la aurícula izquierda. Leve reflujo del medio de contraste hacia la vena ácigos y hacia las venas hepáticas. Grandes vasos mediastínicos sin alteraciones. No se observan linfonodos mediastínicos aumentados de tamaño. Superficies pleurales y pericardio sin alteraciones. Árbol traqueo-bronquial principal permeable. Pulmones adecuadamente insuflados, sin imágenes de condensación ni nódulos. Espondilosis multisegmentaria tóraco-lumbar. Vesícula biliar distendida, con cálculo parcialmente calcificado de 15 mm en su interior.

Impresión:
Examen sin evidencias de tromboembolismo pulmonar.